Tomografía computada de tórax
Hallazgos: Tráquea y bronquios principales permeables, con escaso contenido endoluminal que puede corresponder a secreciones y engrosamiento de las paredes bronquiales. Parénquima pulmonar con patrón en mosaico apical derecho y algunas imágenes de enfisema centrolobulillar sin cambios respecto a examen previo, que puede estar en el contexto de enfermedad de la vía aérea. Opacidades en vidrio esmerilado bilaterales de distribución en parche, presenta aumento respecto a examen previo. Se asocian algunos nódulos centrolobulillares mal definidos y opacidades reticulares y bronquiolectasias en los segmentos basales del pulmón derecho, no evidenciados en examen anterior. Atelectasia parcial de los segmentos basales del LII. Nódulo de 9 mm en segmento superior del lóbulo inferior derecho. Derrame pleural izquierdo, ya evidenciado en examen anterior, de menor cuantía. Engrosamiento pleural bilateral con placas calcificadas a derecha. Pericardio sin alteraciones. Corazón de tamaño aumentado. Calcificaciones en plano valvular aórtico. Grandes vasos mediastínicos de trayecto normal. El tronco y las ramas principales de la arteria pulmonar se encuentran dilatadas, el tronco de la arteria pulmonar mide 33 mm, la raíz de la Aorta mide 35 mm. Ateromatosis calcificada del cayado aórtico y de las arterias coronarias. Linfonodos prevertebrales, paratraqueales, paraesofágicos izquierdos y en ventana aortopulmonar de hasta 12 mm. Esqueleto torácico sin lesiones. Catéter venoso subclavio derecho con su extremo distal en vena cava superior.
Impresión: Patrón en vidrio esmerilado bilateral, que puede tener origen inflamatorio o estar en el contexto de hemorragia alveolar. Cambios fibróticos basales derechos, no presentes en examen previos. Derrame pleural izquierdo. Atelectasia del LII. Signos de hipertensión pulmonar. Linfonodos mediastínicos levemente aumentados de tamaño. Nódulo pulmonar derecho de naturaleza indeterminada. Ateromatosis aortocoronaria.